HALLAZGOS:
Árbol traqueo-bronquial principal permeable. Pulmones adecuadamente insuflados, sin imágenes de condensación. Nódulo de 5 mm redondeado (imagen 164), de bordes bien definidos, en el segmento superior del LID, con calcificación central, sin cambios. (medición semi automática de 5,8 mm) Los nódulos de 5 mm en el segmento basal posterior del LII (imagen 210 y 286), no muestran cambios significativos. Restantes pequeños nódulos subpleurales y pericisurales (imágenes 70, 77, 95, 122, 128 149, 184, 219, 225,), sin variación significativa. No han aparecido nuevos nódulos mayores de 3 mm. Leve enfisema paraseptal, sin cambios. Atelectasias subsegmentarias de la língula inferior y bibasales, sin cambios. Corazón de tamaño normal. Pericardio sin alteraciones Grandes vasos mediastínicos de trayecto y calibre normales. Calcificaciones parietales de la aorta en todos sus segmentos y en arterias subclavias. No se observa linfonodos mediastínicos ni axilares aumentados de tamaño. Esqueleto torácico sin lesiones traumáticas ni infiltrativas evidentes. Cambios degenerativos de columna dorsal. Nódulos tiroideos derechos calcificados, sin cambios.

IMPRESIÓN:
Nódulos pulmonares bilaterales, estables Leve enfisema paraseptal. Ateromatosis aórtica y de vasos supraaórticos.